Tomografía computada de tórax
Antecedentes: CA de colon densidad de recto.
Descripción de hallazgos: Tráquea y bronquios permeables. Escasas imágenes de enfisema. No se observan focos de condensación o nódulos sospechosos. Leve reticulado y vidrio esmerilado periférico bilateral inespecífico. Superficies pleurales normales. Aorta torácica y arteria pulmonar de calibre conservado. Placas de ateroma en la pared aórtica. Corazón de tamaño normal. Linfonodos mediastínicos e hiliares sin alteraciones. Estructura ósea sin lesiones destructivas o infiltrativas.
Impresión diagnóstica: Examen sin hallazgos sugerentes diseminación en el tórax.